TC de tórax
Descripción de hallazgos: Árbol traqueo-bronquial principal permeable. Tubo traqueal a 58mm de la carina, bien posicionado. Atelectasia parcial del lóbulo inferior derecho y subsegmentarias de segmentos basales del lóbulo inferior izquierdo. La opacidad nodular en vidrio esmerilado del segmento posterior del lóbulo superior derecho, persiste sin cambios al comparar con estudio de abril de 2014. Derrame pleural bilateral laminar. Corazón de tamaño normal. No se observa derrame pericárdico. Calcificaciones coronarias. Grandes vasos mediastínicos de calibre y trayecto conservados. Aorta con calcificaciones parietales. Burbujas aéreas en vena innominada, posiblemente contexto de accesos endovenosos. No se observan adenopatías mediastínicas mayores de 10 mm. Algunos linfonodos paraesofágicos de hasta 5 mm. Esqueleto torácico sin lesiones traumáticas ni agresivas evidentes. Prominentes osteofitos de cuerpos vertebrales dorsales.
Impresión: Opacidades bibasales, de aspecto atelectásico. Derrame pleural laminar bilateral. Ateromatosis de aorta y vasos coronarios.